Tomografía computada de tórax
Hallazgos: Árbol traqueo-bronquial principal permeable. Atelectasia prácticamente completa del LID y segmentaria anterior del LSD. Bandas atelectásicas basales izquierdas. No se observa focos de condensación. Mínimo engrosamiento septal liso apical izquierdo. Nódulos sólidos de 6 mm en segmento apicoposterior izquierdo (imagen 123) y subpleural de 4 mm (imagen 89). Moderado-severo derrame pleural derecho con componente cisural. Corazón de tamaño normal. Calcificaciones en plano valvular aórtico y mitral. Pericardio fino. Grandes vasos mediastínicos de trayecto y calibre normales. Ateromatosis mixta aórtica y de troncos supraaórticos, una en aorta descendente de aspecto inestable. No se observan linfonodos mediastínicos aumentados de tamaño. Nódulo tiroideo derecho hipodenso de 10 mm. Esqueleto torácico sin lesiones de aspecto agresivo. Cambios edematosos de la pared torácica preesternal.
Impresión: Moderado-severo derrame pleural derecho. Atelectasia casi total del LID y segmentaria anterior del LSD. Nódulo pulmonar izquierdo indeterminado. Ateromatosis aórtica y supraaórtica. Esclerosis cálcica valvular aórtica y mitral. Nódulo tiroideo derecho. Cambios edematosos pre-esternales.